Hallazgos:
Tráquea y bronquios principales izquierdos permeables. No se observan focos de condensación ni nódulos en el pulmón izquierdo. Signos de pleuroneumonectomía derecha que determina una disminución del volumen torácico del hemitórax ipsilateral. El espacio post neumonectomía se encuentra ocupado aproximadamente en un 50 % por líquido y el otro 50% se encuentra ocupado por aire, asociado a leve engrosamiento difuso de la pared de la cavidad formada, no visualizándose actualmente, la extensión del contenido del espacio post neumonectomía hacia las partes blandas de la pared torácica derecha. No se observa derrame pleural a izquierda. Grandes vasos del mediastino de calibre conservado. Corazón de tamaño conservado. Leve cantidad de líquido pericárdico. Linfonodos mediastínicos de tamaño normal. Esqueleto torácico sin lesiones destructivas. Resección del arco posterior de la 6ta costilla derecha. Imágenes focales hepáticas hipodensas bilaterales, posiblemente quistes.

Impresión:
Control de pleuroneumonectomía derecha con disminución del volumen del hemitórax derecho y sin compromiso actual de las partes blandas de la pared torácica derecha.